TC de tórax
Descripción de hallazgos: Examen técnicamente adecuado, con buena opacificación de la arteria pulmonar y sus ramas. No se observan defectos de llene en el árbol arterial pulmonar compatibles con trombos. Tronco de la arteria pulmonar de 25 mm de diámetro. Corazón levemente aumentado de tamaño. Relación VD/VI < 1. Grandes vasos mediastínicos sin alteraciones. Ateromatosis cálcica aorto-coronaria. No se identifican linfonodos mediastínicos aumentados de tamaño. Leve engrosamiento pleural apical bilateral, inespecífico. No se observa derrame pleural. Pericardio sin alteraciones. Árbol traqueo-bronquial principal permeable. Foco de condensación-atelectasia del segmento anterior del lóbulo superior izquierdo. Escasas imágenes quísticas pulmonares bilaterales, la mayor a izquierda mide 11 mm. No se identifican nódulos sospechosos. En cuerpos vertebrales D4 y D5 se identifican imágenes trabeculadas sugerentes de hemangiomas. Incidentalmente se identifica glándula tiroides aumentada difusamente de tamaño, con incipiente extensión intratorácica.
Impresión: Examen sin evidencias de tromboembolismo pulmonar. Foco de condensación-atelectasia del segmento anterior del LSI. Leve engrosamiento pleural apical bilateral, inespecífico. Leve cardiomegalia. Ateromatosis aortocoronaria. Bocio con incipiente extensión intratorácica.